TC de tórax
Descripción de hallazgos: Examen técnicamente adecuado con buena opacificación del tronco y las ramas de arteria pulmonar, que se observan de calibre normal y permeables, no hay evidencia de trombo embolismo. Tráquea y bronquios principales permeables. Nódulo del LSD sin cambios significativos respecto a tomografía del primero de junio. Opacidades planas con aspecto de atelectasia subsegmentarias en ambos lóbulos inferiores. Corazón y grandes vasos del mediastino de calibre y trayecto normal, sin adenopatías mediastínicas. No hay derrame pleural ni pericárdico. Lesión ósea destructiva y gran derrame articular en el hombro izquierdo y en menor medida al hombro derecho, ya conocidos. Se observa una fractura parcialmente consolidada del 11º arco costal posterior derecho.
Impresión: Examen negativo para tromboembolismo pulmonar. Atelectasia bibasal. Fractura costal derecha.